Informe de TC de tórax
Hallazgos: Árbol traqueobronquial permeable. No se observan focos de condensación ni nódulos sospechosos. Nódulos pulmonares derechos con patrón de calcificación benigna. Enfisema centrolobulillar en trazas. Blandas atelectásicas bibasales. Superficies pleurales y pericardio sin alteraciones. Grandes vasos mediastínicos de calibre conservado. Ateromatosis calcificada aórtica y de arteria subclavia izquierda Corazón de tamaño normal. Calcificaciones coronarias No se observan linfonodos mediastínicos aumentadas de tamaño. No se identifican lesiones óseas destructivas en el esqueleto torácico.
Impresión: Estudio sin evidencia de diseminación torácica de primario conocido. Enfisema centrolobulillar en trazas. Ateromatosis aórtica, coronaria y de vasos supraaórticos.